TOMOGRAFÍA COMPUTADA DE TÓRAX

DESCRIPCIÓN DE HALLAZGOS:
Tráquea y bronquios principales permeables. Aumento de tamaño de un nódulo periférico del segmento basal posterior del lóbulo inferior derecho (imagen 200), el que actualmente mide 7 mm y previamente 5 mm. Los restantes pequeños nódulos pulmonares conocidos impresionan sin cambios. Las lesiones quísticas aéreas pulmonares pequeñas también se observan sin cambios. No hay presencia de derrame pleural. Corazón de tamaño normal. Calcificaciones en arterias coronarias, stent en DA. Secuela de infarto septoapical del VI. No hay presencia de derrame pericárdico. Grandes vasos mediastínicos de calibre y trayecto conservados. Escasas calcificaciones parietales aórticas. No hay presencia de adenopatías mediastínicas. Reservorio de quimioterapia en región pectoral derecha, con extremo distal en vena cava superior, sin cambios. Esqueleto torácico sin lesiones destructivas evidentes.

IMPRESIÓN:
Aumento de tamaño de un nódulo pulmonar del LID.